Tomografía computada de tórax
Hallazgos: Vía aérea principal permeable. Persiste el engrosamiento bronquial moderado basal bilateral, mal definido por artefactos de movimiento. Atelectasia de subsegmento lingular. Persisten nódulos y masas con halo en vidrio esmerilado descritas en TC previa, las que se mantienen de similar tamaño o han disminuido. Algunas presentan franca cavitación en este control. A modo de ejemplo, la mayor en el LSI media 43 x 28 mm y actualmente mide 40 x 26 mm. Persiste derrame pleural a izquierda, leve sin engrosamiento pleural demostrable. Superficie pericárdica sin alteraciones. Corazón de tamaño normal. Grandes vasos mediastínicos de calibre y trayecto normales. El tronco de la arteria pulmonar mide 24 mm y la aorta ascendente mide 33 mm. No se observan linfonodos mediastínicos aumentados de tamaño. Esqueleto óseo sin lesiones destructivas. Columna vertebral torácica con cambios degenerativos.
Impresión diagnóstica: Hallazgos concordantes con el diagnóstico de Granulomatosis con Poliangeitis, con compromiso pulmonar y bronquial. Leve disminución de las masas y nódulos pulmonares bilaterales al comparar con estudio anterior. Atelectasia con oclusión bronquial del segmento lingular inferior. Derrame pleural izquierdo leve.